TOMOGRAFÍA COMPUTADA DE TÓRAX

HALLAZGOS:
Adecuado contraste de la arteria pulmonar y sus ramas, no se identifica defectos de llene sugerentes de trombos. Tronco arterial pulmonar de calibre normal. Corazón de tamaño normal, no se observa derrame pericárdico. Tiroides aumentada de tamaño, especialmente el lóbulo izquierdo. No se observa derrame pleural. Ascenso de la cúpula diafragmática derecha. Adenopatías subcarinales e hiliares derechas de hasta 24 mm en la región subcarinal. Vía aérea principal permeable. Atelectasia parcial del lóbulo medio y segmentos anteriores del lóbulo inferior derecho. Nódulo pulmonar sólido de 9 mm en el segmento basal lateral del lóbulo inferior derecho y nódulo de 4 mm en el segmento basal posterior del lóbulo inferior izquierdo. Masa de centro hipodenso de 30 mm en el segmento basal posterior del lóbulo inferior derecho. Sin lesiones óseas de carácter agresivo.

IMPRESIÓN:
Sin evidencia tromboembolismo pulmonar. Masa pulmonar del lóbulo inferior derecho, de aspecto neoplásico. Nódulos pulmonares bilaterales de naturaleza indeterminada. Adenopatías mediastínicas e hiliares derechas. Bocio.